TC de tórax

Descripción de hallazgos:
Examen técnicamente adecuado, con buena opacificación de la arteria pulmonar y sus ramas. No se observan defectos de llene en el árbol arterial pulmonar compatibles con trombos. Tronco de la arteria pulmonar de 20 mm de diámetro. Aumento del tamaño cardiaco a expensas del crecimiento del ventrículo derecho, con relación VD/VI < 1. Aorta elongada, de calibre conservado, con placas ateromatosas calcificadas en su arco y segmento descendente. No se observan linfonodos mediastínicos aumentados de tamaño. Superficies pleurales y pericardio sin alteraciones. Árbol traqueo-bronquial principal permeable. No se observan imágenes de condensación ni nódulos sospechosos. Bandas atelectásicas en língula, lóbulo medio y ambas bases pulmonares. Esqueleto torácico sin lesiones traumáticas ni infiltrativas evidentes. Hernia hiatal

Impresión:
Examen sin evidencias de tromboembolismo pulmonar. Cardiomegalia. Hernia hiatal